Tomografía computada de tórax
Hallazgos: Vía aérea central permeable, escasas secreciones adosadas a la pared de la tráquea. Parénquima pulmonar poco insuflado, presentando extensas áreas de relleno alveolar de predominio peribroncovascular que compromete tanto lóbulos superiores como inferiores, en algunas áreas con patrón perilobulillar. Estas opacidades no eran evidentes en estudio previo. Derrame pleural bilateral de leve cuantía. No hay derrame pericárdico. Adenopatías mediastínicas subcarinales, y paratraqueal izquierda, en general han aumentado de tamaño a modo de ejemplo un ganglio paratraqueal izquierdo mide 12 mm vs 6 mm en estudio previo. Adenopatías hiliares izquierdas, no evidentes en estudio previo. Aorta arteria pulmonar de calibre normal. Algunas imágenes de impactación mucosa bronquial. Vía venosa por extremidad superior derecha con extremo en vena cava superior.
Impresión: Relleno alveolar multifocal extenso, con algunas características sugerentes de neumonía organizada, y que no era evidente en estudio previo. Aumento de tamaño de adenopatías hiliares y mediastínicas. Persiste leve derrame pleural bilateral sin cambios.